TC de tórax
Descripción de hallazgos: Arbol tráqueobronquial principal permeable. Al igual que en el estudio previo se advierte un compromiso pulmonar parcheado en ambos campos pulmonares, caracterizado por áreas de disminución del volumen pulmonar, alteración de la arquitectura, con opacidades reticulares intra e interlobulillares, bronquiectasias, líneas e interfases irregulares, comprometiendo principalmente a ambos lóbulos inferiores, lóbulo medio, língula y lóbulo superior izquierdo, donde se asocia a densidades centrolobulillares, estas alteraciones no han variado significativamente respecto al control previo. No se han agregado nuevas alteraciones pulmonares, en particular no observo áreas de panalización. No hay signos de derrame pleural ni pericárdico. Aorta y arteria pulmonar de calibre normal. Corazón de tamaño normal. Hay un nódulo subcutáneo de unos 15 mm de diámetro, que en estudio anterior correspondía a un foco de aumento de la densidad del tejido adiposo, y puede corresponder a un foco de necrosis subcutánea en la región paraesternal.
Impresión: Control alejado de neumonia viral, mostrando focos de fibrosis residual en ambos campos pulmonares, que no han variado significativamente respecto a controles previos.